TC DE TÓRAX

HALLAZGOS:
Examen técnicamente adecuado, con buena opacificación de la arteria pulmonar y sus ramas. No se observan defectos de llene en el árbol arterial pulmonar compatibles con trombos. Tronco de la arteria pulmonar de 27 mm de diámetro. Cámaras cardiacas de tamaño conservado, con relación VD/VI < 1. Grandes vasos mediastínicos sin alteraciones. No se observan linfonodos mediastínicos aumentados de tamaño. Pericardio sin alteraciones. Derrame pleural leve a izquierda. Asociado a atelectasias pasivas en los segmentos posteriores. Árbol traqueo-bronquial principal permeable. Pulmones sin imágenes de condensación ni nódulos mayores de 6 mm. Esqueleto torácico sin lesiones infiltrativas evidentes. Cambios quirúrgicos de la pared abdominal.

IMPRESIÓN:
Examen sin evidencias de tromboembolismo pulmonar. Leve derrame pleural izquierdo.